Tomografía computada de tórax
Descripción de hallazgos: Árbol tráqueo-bronquial principal permeable. No se observa imágenes de condensación ni nódulos. Pleura sin alteraciones. Corazón de tamaño normal. Grandes vasos mediastínicos de trayecto y calibre normal. No se observa linfonodos mediastínicos aumentados de tamaño. Esqueleto sin lesiones infiltrativas ni traumáticas.
Impresión: Examen sin hallazgos patológicos.